Informe de TC de tórax
Hallazgos: Examen técnicamente adecuado, con buena opacificación de la arteria pulmonar y sus ramas. No se observan defectos de llene en el árbol arterial pulmonar compatible con trombos. Tronco de la arteria pulmonar de 28 mm de diámetro. Cámaras cardíacas con de tamaño conservado, con relación VD/VI < 1. Ateromatosis coronaria. Grandes vasos mediastínicos de calibre normal. Placas parietales calcificadas de la aorta, del origen de los vasos supraaórticos y en la bifurcación de tronco arterial braquiocefálico, que no determinan estenosis significativa. No se observan linfonodos mediastínicos aumentados de tamaño. Superficies pleurales y pericardio sin alteraciones. Árbol traqueobronquial principal permeable. Extensas opacidades en vidrio esmerilado de predominio periférico que compromete todos los lóbulos pulmonares, algunas de ellas condensantes más acentuados a derecha. Atelectasia parcial del lóbulo inferior derecho y subsegmentaria del lóbulo inferior izquierdo. Ascenso del hemidiafragma derecho y hernia hiatal con ascenso del fondo gástrico hacia el tórax. En el torácico sin lesiones de aspecto traumático o agresivo. Esteatosis hepática.
Impresión: Examen sin evidencias de tromboembolismo pulmonar. Hallazgos compatibles con neumonía con patrón típico para COVID 19. Ascenso del hemidiafragma derecho. Hernia hiatal. Ateromatosis aortocoronaria y de vasos supraaórticos.